Tomografía computada de tórax
Hallazgos: Tráquea y bronquios principales permeables, de calibre normal. Parénquima pulmonar de estructura normal sin focos de condensación. Pequeño nódulo de 5 mm en la base izquierda. Grandes vasos de trayecto normal. La aorta ascendente mide 41 mm y la descendente 27 mm. Placas de calcio en la pared aórtica. El tronco de la arteria pulmonar mide 23 mm. Corazón de tamaño normal. Leve cantidad de líquido percárdico. Adenopatías hiliares y mediastínicas, las de mayor tamaño paratraqueal de 3.3 cm que puede corresponder a un conglomerado y subcarinal de 3,3 cm. Adenopatías axilares bilaterales a derecha de hasta 3.6 cm y a izquierda de 4.2 cm. Adenopatías cervicales. Adenopatías retrocrurales y paracardiacas. Fracturas costales izquierdas antiguas.
Impresión: Adenopatías hiliares, mediastínicas y axilares. Leve derrame pericárdico. Pequeño nódulo pulmonar izquierdo de naturaleza indeterminada. Leve dilatación de aorta ascendente. Aterosclerosis aórtica.